TOMOGRAFÍA COMPUTADA DE TÓRAX

DESCRIPCIÓN DE HALLAZGOS:
Tráquea y bronquios principales permeables, con escasas secreciones bronquiales. Bronquiectasias cilíndricas aisladas en lóbulo medio y lóbulo inferior izquierdo, asociadas a algunas bandas parenquimatosas, con signos de disminución de volumen. Retracciones pleuroparenquimatosas calcificadas en los ápices de los lóbulos superiores. Pequeñas opacidades parcheadas en vidrio esmerilado peribroncovasculares presentes en todos los lóbulos pulmonares. No se observa focos de condensación. No se identifica nódulos pulmonares mayores a 4 mm. Sin derrame pleural ni pericárdico. Corazón de tamaño normal. Grandes vasos mediastínicos de trayecto normal. Dilatación aneurismática de la aorta torácica ascendente que alcanza los 50 mm de calibre, que se extiende desde la unión sino-tubular hasta el cayado aórtico proximal. Dilatación de arterias bronquiales provenientes desde arco aórtico y aorta descendente, hasta 4 mm. Adenopatías hiliares derechas de hasta 10 mm de diámetro menor. Linfonodos paratraqueales, subcarinales e hiliares derechos de tamaño normal, con calcificaciones. Lesión de estirpe lipomatosa en el espesor del músculo dorsal ancho izquierdo, de 65 mm de diámetro mayor.

IMPRESIÓN DIAGNÓSTICA:
Opacidades en vidrio esmerilado bilaterales, posiblemente de etiología inflamatoria. Cambios de aspecto secuelar pleuropulmonares bilaterales, posiblemente tuberculosis antigua. Aneurisma de la aorta torácica ascendente. Dilatación de arterias bronquiales. Pequeñas adenopatías hiliares derechas. Lesión de estirpe lipomatosa en el espesor del músculo dorsal ancho izquierdo, posiblemente lipoma.